Tomografía computada de tórax
Hallazgos: Árbol traqueo-bronquial principal permeable. Pulmones adecuadamente insuflados, sin imágenes de condensación. Nódulo de 3 mm en el segmento anterior de lóbulo superior derecho (imagen 104). Pequeño nódulo de 2 mm en el segmento basal posterior del lóbulo inferior izquierdo (imagen 95, serie en prono). Mínimo enfisema en el lóbulo superior derecho. Superficies pleurales y pericardio sin alteraciones. Corazón de tamaño normal. Calcificaciones en arterias coronarias. Grandes vasos mediastínicos de trayecto y calibre normales. Escasas placas de ateroma parcialmente calcificadas aórticas. No se observa linfonodos mediastínicos aumentados de tamaño. Esqueleto torácico sin lesiones traumáticas ni infiltrativas evidentes.
Impresión: Pequeños nódulos pulmonares bilaterales de naturaleza indeterminada. Ateromatosis aortocoronaria.